DESCRIPCIÓN DE HALLAZGOS: Vía aérea central permeable. Engrosamiento difuso de las paredes bronquiales. Bronquiectasias en la língula. Ocupación por secreciones de bronquios segmentarios basales derechos. No se identifica focos de condensación. Nódulo pulmonar sólido de 6 mm en el segmento anterior del lóbulo superior izquierdo. Enfisema centrolobulillar confluente y paraseptal sustancial, de predominio en los segmentos superiores. Áreas de vidrio esmerilado periféricas en lóbulos inferiores, mayor a derecha, que impresionan de origen hipoventilatorio. Algunas áreas de relleno alveolar periféricas en el lóbulo inferior derecho y aumento de grosor de la pared de algunas áreas de enfisema. Superficies pleurales y pericardio sin alteraciones. Corazón de tamaño normal. Grandes vasos mediastínicos de trayecto y calibre conservado. Placas de ateroma no calcificadas en aorta descendente. Discreta dilatación de arterias bronquiales. Adenopatías hiliares derechas de 13 mm. Esqueleto torácico sin lesiones óseas de aspecto agresivo.
IMPRESIÓN: Pequeñas áreas de relleno alveolar y engrosamiento parietal de quistes enfisematosos en la base derecha, que puede ser de origen inflamatorio - infeccioso. Extenso enfisema pulmonar. Adenopatías hiliares derechas. Pequeño nódulo pulmonar de lóbulo superior izquierdo, de naturaleza indeterminada. Ateromatosis aórtica.